Tomografía computada de tórax
Descripción de hallazgos: Árbol traqueo-bronquial principal permeable. Patrón reticular bilateral de predominio basal y subpleural, asociado a bronquiolectasias por tracción hacia los segmentos posteriores, mayor a derecha, de distribución heterogénea, con escasas opacidades en vidrio esmerilado intralobulillar en las áreas de fibrosis. No se identifica imágenes de condensación ni nódulos sospechosos. Superficies pleurales y pericardio sin alteraciones. Corazón de tamaño normal. Grandes vasos mediastínicos de trayecto y calibre normales. No se observa linfonodos mediastínicos mayores de 10 mm. Esqueleto torácico sin lesiones infiltrativas. Foco de enostosis en la plataforma inferior del cuerpo vertebral T6. Nódulo tiroideo derecho de 14 mm.
Impresión diagnóstica: Enfermedad pulmonar intersticial fibrosante, con patrón de UIP. Nódulo tiroideo derecho.